TOMOGRAFÍA COMPUTADA DE TÓRAX
HALLAZGOS: Tráquea y bronquios principales permeables. Pequeños focos de condensación periféricos y numerosas opacidades nodulares peribroncovasculares en segmentos basales de ambos lóbulos inferiores, de predominio izquierdo. Se asocia leve engrosamiento bronquial de similar distribución. Bandas atelectásicas bibasales. No identifico nódulos pulmonares de carácter sospechoso. No se observa derrame pleural ni pericárdico. Corazón de tamaño normal. Adenopatía paratraqueal inferior izquierda de 14 mm. Fractura y aplastamiento del cuerpo vertebral de T7, con barras y tornillos de fijación de la columna torácica Dos lesiones sólidas paravertebrales derechas (2) de hasta 38 mm en su eje axial máximo adyacentes a los cuerpos vertebrales 6°-7° y 11° dorsales y otras dos lesiones sólidas subpleural adyacentes al tercer arco costal anterior y sexto arco posterior izquierdo, que determinan remodelación y destrucción de la cortical ósea adyacente. Pequeños engrosamientos nodulares subpleurales a derecha adyacentes al cuarto y quinto arco costal anterior. También se identifican algunas pequeñas lesiones osteolíticas en algunos cuerpos vertebrales y esternales, este último con imagen sugerente de fractura antigua con signos de consolidación del cuerpo esternal. Reservorio de quimioterapia región pectoral izquierda, con extremo distal del catéter en tronco braquiocefálico.
IMPRESIÓN: Pequeños focos de condensación y signos de bronquiolitis infecciosa de ambos lóbulos inferiores, de predominio izquierdo. Adenopatía paratraqueal izquierda de naturaleza indeterminada. Lesiones sólidas paravertebrales y adyacentes a los arcos costales de aspecto neoplásico.